Hallazgos:
Árbol tráqueo-bronquial principal permeable. Grandes vasos mediastínicos de trayecto y calibre normal. En el segmento apical del lobulo superior derecho, se observa pequeña bula. En el lobulo medio derecho se identifican 3 nódulos, y 1 en el segmento posterior del lobulo inferior izquierdo, no mayores a 4 mm. No se observa derrame pleural ni sombras de condensación Adenopatias hiliares derechas e izquierdas, paratraqueales y subcarinales, todas de 1 cm de diámetro menor, aproximadamente. Corazón de tamaño normal.

Impresión diagnóstica:
Nódulos pulmonares en el lobulo medio del pulmon derecho e inferior del pulmon izquierdo, de carácter inespecifico. Adenopatías perihiliares derechas e izquierdas, paratraqueales y subcarinales.